INFORME DE TC DE TÓRAX
HALLAZGOS: Tráquea y bronquios principales permeables. Engrosamiento difuso de las paredes bronquiales, con moderada distorsión del lúmen de los bronquios segmentarios y bronco estenosis del origen del bronco segmentario superior para el lóbulo inferior izquierdo. Pulmones hiper insuflados, con moderado enfisema y extensas áreas de disminución de la densidad vascular del parénquima pulmonar concordante con bronquiolitis obliterativa, especialmente hacia lóbulos inferiores, este compromiso difuso no ha variado significativamente al comparar con estudio previo. Líneas parenquimatosas retráctiles en ambos lóbulos superiores, de aspecto residual sin variación. Opacidad en banda en la periferia de segmento basal posterior del lóbulo inferior izquierdo, con límites espiculados, la cual mide aproximadamente 26 mm que en estudio previo correspondía sólo a una atelectasia retráctil, corazón y vasos del mediastino de calibre y trayecto normal, calcificaciones aórticas y coronarias. Sonda enteral con extremo distal en el estómago.
IMPRESIÓN: Compromiso pulmonar difuso con componentes de bronquiolitis obliterativa y moderado enfisema, sin variación significativa. Opacidad en banda espiculada basal posterior de lóbulo inferior izquierdo, más evidente que en estudio previo, se sugiere controlar para descartar una lesión proliferativa subyacente. Ateromatosis aorto coronaria. No observo foco de consolidación.